TOMOGRAFÍA COMPUTADA DE TÓRAX
HALLAZGOS: Árbol traqueo bronquial principal permeable. Signos de fibrosis pulmonar, caracterizada por bronquiectasias por tracción, patrón reticular y en panal de predominio póstero-basal, levemente mayor en el pulmón izquierdo, sin cambios significativos en comparación a estudio previo. Persisten áreas en vidrio esmerilado en regiones sin compromiso fibrótico. Pequeños nódulos calcificados, menores de 3 mm, en el segmento basal lateral del lóbulo inferior derecho (imagen 159), en el segmento anterior del lóbulo superior izquierdo (imagen 78) y en el segmento superior del lóbulo inferior izquierdo (imagen 104), sin cambios. No se observa derrame pleural. Corazón de tamaño normal Grandes vasos mediastínicos de trayecto normal. El tronco de la arteria pulmonar presenta aumento de calibre y mide 32 mm. Ateromatosis calcificada aortocoronaria y de vasos supraórticos. Linfonodos mediastínicos prominentes, el mayor; para traqueal inferior mide 17 mm de diámetro en su eje corto, de similares características a estudio previo. Espondilosis dorsal.
IMPRESIÓN DIAGNÓSTICA: Fibrosis pulmonar con patrón de neumonia intersticial usual, sin cambios significativos en relación a estudio previo. Persistencia de las opacidades en vidrio esmerilado bilaterales. Dilatación de la arteria pulmonar. Adenopatías mediastínicas. Ateromatosis aortocoronaria.